DESCRIPCIÓN DE HALLAZGOS: Densidades lineales irregulares de aspecto cicatricial en el lobulo superior derecho, asociadas a bronquiectasias. En el vértice del hemitórax derecho se observa arterias sistémicas no bronquiales dilatadas en la grasa subpleural que penetran al parénquima pulmonar. Unas se originan desde una rama que nace desde el aspecto postero superior de la arteria subclavia derecha. Las otras se originan desde dos ramas intercostales que nacen desde la cara medial de la aorta descendente a la altura del bronquio fuente izquierdo. La arteria bronquial derecha es normotópica, nace desde la cara ántero-lateral de la aorta descendente a la altura del bronquio fuente izquierdo. No se logra identificar la arteria bronquial izquierda. La arteria pulmonar se observa de calibre normal. No se observa focos de condensación. No se observa linfonodos mediastínicos aumentados de tamaño.
IMPRESIÓN DIAGNÓSTICA: Bronquiectasias y lesiones cicatriciales en el lóbulo superior derecho que probablemente corresponde al sitio de la hemoptisis.. Las probables arterias responsables son una rama arterial sistémica no bronquial proveniente de la arteria subclavia derecha y dos ramas sistémicas no bronquiales provenientes de la aorta descendente.